Informe de TC de tórax
Descripción de hallazgos: Catéter venoso yugular derecho con su extremo en la vena cava superior. Se observan defectos de llene en ramas arteriales de los segmentos basales anteromedial posterior y lateral del lóbulo inferior izquierdo compatibles con trombos. Tronco de la arteria pulmonar aumentado de calibre, de 33 mm de diámetro Leve aumento del diámetro transverso del ventrículo derecho con relación VD/VI > 1, con tenue desplazamiento del septo interventricular. No se observan linfonodos mediastínicos aumentados de tamaño. Pericardio sin alteraciones. Leve derrame pleural bilateral. Árbol traqueo-bronquial principal permeable, con secreciones traqueales. Atelectasias subsegmentarias basales bilaterales y en el lóbulo medio. No se observan nódulos mayores a 4mm. Cambios degenerativos dorsales multisegmentarios. Acuñamiento anterior del cuerpo vertebral L1. Sonda enteral con su extremo en el estómago.
Impresión diagnóstica: Tromboembolismo pulmonar con signos de sobrecarga ventricular derecha. Leve derrame pleural bilateral, asociado a atelectásicas subsegmentarias bilaterales. Fractura con acuñamiento anterior del cuerpo vertebral de L1.